Tomografía computada de tórax
Descripción de hallazgos: Árbol traqueo bronquial principal permeable. Pulmones sin imágenes de condensación ni nódulos sospechosos. Superficies pleurales y pericardio sin alteraciones. Corazón de tamaño normal. Grandes vasos mediastínicos de trayecto y calibre normales. No se observa adenopatías mediastínicas aumentadas de tamaño. Disminución del diámetro anteroposterior de la caja torácica, con un índice de Haller de 3.0. El esternón presenta una angulación hacia la derecha de 21° respecto del plano horizontal. No se observa lesiones traumáticas ni destructivas.
Impresión: Significativo tilt esternal, pectus excavatum.